Informe de TC de tórax

Hallazgos:
Árbol traqueo-bronquial principal permeable con bronquio traqueal para el segmento apical del lóbulo superior derecho. Pulmones adecuadamente insuflados, con algunos focos en vidrio esmerilado en lóbulos medios e inferior derecho sin cambios en comparación a examen previo. Ha aumentado de tamaño la imagen nodular del segmento basal posterior derecho, mide 52 mm, con una gran cavitación excéntrica y nivel hidroaéreo. En su espesor hay elementos de sutura. Superficies pleurales y pericardio sin alteraciones. Corazón de tamaño normal. Grandes vasos mediastínicos de trayecto y calibre normales. El tronco de la arteria pulmonar mide 23 mm. No se observan linfonodos mediastínicos aumentados de tamaño. Esqueleto torácico sin lesiones.

Impresión:
Nódulo pulmonar derecho cavitado de mayor tamaño que en examen previo. Tenues opacidades pulmonares en vidrio esmerilado sin cambios.